Informe de TC de tórax
Descripción de hallazgos: Aorta torácica de calibre y morfología normal. La aorta ascendente mide 2.8 y la aorta descendente 2.6 cm medido a nivel de la bifurcación de la arteria pulmonar. Corazón de tamaño conservado. No se observa derrame pericárdico. Esófago de morfología conservada. No se observa linfonodos hiliares o mediastínicos aumentados de tamaño. En el parénquima pulmonar no se visualizan focos de condensación ni nódulos. Superficies pleural normales, no hay derrame pleural ni neumotórax.
Impresión: Examen sin hallazgos sugerentes de disección aórtica. No se observan otros hallazgos.